Tomografía computada de tórax
Descripción de hallazgos: Árbol tráqueo-bronquial principal permeable. Grandes vasos mediastínicos de trayecto y calibre normal. Tronco de arteria pulmonar de 28 mm. Aorta ascendente mide 28 mm y la aorta descendente mide 22 mm. Pulmones bien insuflados, sin imágenes de condensación. Numerosos nódulos pulmonares (al menos 25) con tamaños que varían entre 3 y 7 mm. En el segmento apico posterior del LSI se observa un nódulo en vidrio esmerilado 8 mm Banda atelectásica en el lóbulo medio. Quiste enfisematoso pulmonar de 10 mm en el LSI. No se observa derrame pleural. No se observa linfonodos mediastínicos aumentados de tamaño. Corazón de tamaño normal.
Impresión: Numerosos nódulos pulmonares bilaterales compatibles con implantes secundarios. Banda atelectásica en el lóbulo medio.